Hallazgos:
Árbol tráqueo-bronquial principal permeable. Grandes vasos mediastínicos de trayecto y calibre normal. Pulmones bien insuflados, sin imágenes de condensación. Nódulos pulmonares descritos en segmentos lateral de LM, superior del LID y ápicoposterior de LSI sin cambios respecto a estudio previo (todos menores de 3 mm). Enfisema centrolobulillar y paraseptal de predominio apical. No se observa derrame pleural. No se observa linfonodos mediastínicos aumentados de tamaño. Corazón de tamaño normal.

Impresión:
Nódulos pulmonares sin cambios respecto a estudio previo. Enfisema pulmonar.